TC de tórax
Hallazgos: Vía aérea central permeable. Pulmones adecuadamente insuflados, sin focos de condensación ni nódulos sospechosos. No identifico derrame pleural, neumotórax ni neumomediastino. Corazón de tamaño normales, sin derrame pericárdico. Grandes vasos mediastínicos de trayecto y calibre normales. No se identifican adenopatías mediastínicas. Esqueleto óseo torácico sin lesiones óseas de aspecto agresivo. En cortes visibles de abdomen se identifica cuerpo extraño lineal sugerente de alambre de 30 mm localizado la segunda porción del duodeno. Pequeñas hernias de Bochdalek a derecha con contenido adiposo, sin signos de complicación.
Impresión diagnóstica: Cuerpo extraño metálico en la segunda porción del duodeno con aspecto de alambre.